INFORME DE TC DE TÓRAX
ANTECEDENTES CLÍNICOS: Descartar coartación de aorta. HTA segundaria.
HALLAZGOS: Aorta torácica de calibre y trayecto conservado en todos sus segmentos. Las medidas de la aorta son: Anillo valvular aórtico de 22 x 20 mm. Porción sinusal de 24 x 24 x 24 mm. Unión sino tubular de 22 x 24 mm. Aorta ascendente proximal 20 x 24 mm. Aorta ascendente distal de 23 x 22 mm Arco aórtico transverso 20 x 21 mm. Arco aórtico distal de 18 x 20 mm. Aorta descendente proximal de 20 x 18 mm. Aorta descendente distal de 19 x 18 mm. Aorta descendente altura del tronco celiaco 17 x 15 mm Arteria pulmonar mide 23 mm de diámetro. El corazón es de tamaño normal. No se observan linfonodos mediastínicos aumentado de tamaño. Superficies pleural y pericardio sin alteraciones. Vía aérea principal permeable. No se observa focos de condensación pulmonar ni nódulos mayores de 5 mm de diámetro. Esqueleto torácico sin lesiones óseas ni destructivas.
IMPRESIÓN DIAGNÓSTICA: No se observan signos sugerentes de coartación aórtica.